TOMOGRAFÍA COMPUTADA DE TÓRAX
HALLAZGOS: Árbol traqueo-bronquial principal permeable. Artefacto de movimiento respiratorio hacia las bases. No se observa focos de condensación ni nódulos sospechosos. Atelectasias bibasales, mayor a derecha. Imágenes hiperdensas en los bronquios periféricos de los lóbulos inferiores, que pueden corresponder a calcificaciones o a medio contraste. Leve derrame pleural derecho. Moderado derrame pericárdico, con densidad discretamente superior al agua. Corazón tamaño normal. Calcificación de arterias coronarias. Grandes vasos mediastínicos de trayecto y calibre normales. Ateromatosis cálcica en aorta descendente y vasos supraaórticos. Clips quirúrgicos de anastomosis en vena cava inferior. Linfonodos mediastínicos de tamaño normal. Esqueleto torácico sin lesiones traumáticas ni destructivas.
IMPRESIÓN: Moderado derrame pericárdico. Leve derrame pleural derecho. Ateromatosis cálcica aorto-coronaria.